Informe de TC de tórax

Descripción de hallazgos:
Tubo orotraqueal con extremo insinuado en bronquio fuente derecho. Árbol tráqueo-bronquial principal permeable, con contenido a nivel de carina y bronquio fuente izquierdo, que puede corresponder a secreciones. Engrosamiento intersticial peribroncovascular de predominio en lóbulos inferiores, segmentos posterior y ápicoposterior de lóbulos superiores, asociado a imágenes de relleno alveolar y vidrio esmerilado mal delimitadas en las mismas localizaciones, con algunas opacidades en bandas subsegmentarias de aspecto atelectásico. Pulmones bien insuflados, sin sombras de condensación ni nódulos. No se observa derrame pleural. Grandes vasos mediastínicos de trayecto y calibre normal. Corazón aumentado de tamaño. Porción visible de aorta abdominal aumentada de calibre, de 3,8 cm de diámetro a nivel del tronco celiaco (Se cuenta con AngioTC de julio del 2009 que demuestra disección aórtica). Incidentalmente se observa contenido denso de 2mm en vesícula biliar.

Impresión diagnóstica:
Hallazgos compatibles con neumonia aspirativa inicial. Dilatación aneurismática de aorta abdominal en el contexto de disección aórtica antigua. Colelitiasis.